TC de tórax

Antecedentes:
Descartar tromboembolismo pulmonar y neoplasia oculta, TVP pierna izquierda.

Hallazgos:
Adecuado contraste de la arteria pulmonar y sus ramas, no se observa defectos de llene sugerentes de trombos. Tronco arterial pulmonar de calibre normal. Corazón de tamaño normal. Aorta torácica permeable de calibre conservado. No se observa adenopatías. Superficie pleural lisa, sin derrame. Vía aérea principal permeable. No se observa focos de condensación.Bandas atelectásicas basales bilaterales. Leve enfisema pulmonar paraseptal. Dos nódulos sólidos de 5 mm en los segmentos basal lateral del lóbulo inferior derecho (249) y basal posterior del lóbulo inferior izquierdo (221). Otros nódulos de 4 mm bilaterales. Cisura accesoria en el lóbulo superior izquierdo, como variante anatómica. No se observa lesiones óseas destructivas.

Impresión:
Sin evidencia tromboembolismo pulmonar. Pequeños nódulos pulmonares bilaterales de naturaleza indeterminada. Leve enfisema pulmonar.